Informe de TC de tórax

Descripción de hallazgos:
Examen limitado por artefacto de movimiento. Árbol tráqueo-bronquial principal permeable. Pulmones bien insuflados, sin imágenes de condensación. Banda atelectasica basal izquierda. No se observa derrame pleural ni neumotórax. No se observa linfonodos mediastínicos aumentados de tamaño. Esófago dilatado hasta 22 mm, con contenido liquido en su interior.Hernia hiatal con diametro de 36mm, contiene un segmento de fondo gastrico. Cavidades cardiacas de tamaño normal. No se observa derrame pericardico. Grandes vasos mediastínicos de calibre normal. Placas de ateroma calcificadas, algunas de ellas ulceradas.

Impresión:
Distensión esofágica.Hernia hiatal. Ateromatosis calcica de la aorta.